Tomografía computada de tórax

Descripción de hallazgos:
Árbol tráqueo bronquial permeable. Pulmones adecuadamente insuflados. Nódulo subsólido de 7 mm en el lobulo inferior derecho (imagen 119). Superficies pleurales y pericardio sin alteraciones. Corazón de tamaño normal. Grandes vasos mediastínicos de trayecto y calibre normales. Aorta ascendente de 27 mm con calcificaciones en arco . Calcificaciones en arterias coronarias. Arteria pulmonar de 29 mm. Linfonodo paratraqueal inferior de 8.7 mm. Suturas en relación a estómago modificado quirúrgicamente. Nódulo tiroideo de aspecto sólido de 20 mm. Espondilosis de columna dorsal.

Impresión diagnóstica:
Examen sin evidencias actuales de enfermedad del tejido conectivo. Nódulo subsólido en el lobulo inferior derecho. Nódulo tiroideo. Ateromatosis aórtica.